Hallazgos: Árbol traqueo-bronquial principal permeable. Leve engrosamiento de las paredes bronquiales, ocupación de contenido hipodenso de los bronquios segmentarios de los lóbulos inferiores Moderado enfisema bilateral centrolobulillar de mayor compromiso en el lóbulo superior derecho, con algunas bulas en el LS y LID. Extensa masa de densidad de partes blandas, con áreas hipodensas de aspecto necrótico, compromete los segmentos apical y posterior del LSD y superior del LID, invade la pared torácica determinando compromiso osteoliticos del 7° y 8° arcos costales posteriores y cuerpos vertebrales T6-T8, con extensión al interior del canal raquídeo en esos niveles. La masa presenta una extensión nodular hacia anterior de 2 mm, que alcanza el hilio pulmonar derecho Nódulo (2) de 5 y 4 mm en el segmento anterior del LSD y el segmento superior del LID (imagen 75,87) Grandes vasos mediastínicos de trayecto normales. Aorta ascendente mide 42 mm en su eje axial, tronco de la arteria pulmonar 26 mm. Extensa ateromatosis de vasos-supraaorticos, aórtico, coronaria, con una placa calcificada en el origen de la arteria mesentérica superior No se observan linfonodos mediastínicos aumentados de tamaño En las imágenes del abdomen superior se observa una lesión focal hepática hipodensa en el segmento IVa IMPR
Impresión diagnóstica: Extensa masa en el LSD y LID, de aspecto neoplásico con extensión a la pared torácica y al canal raquídeo según lo descrito. Moderado enfisema pulmonar. Dilatación de la aorta ascendente. Ateromatosis cálcica aortica-coronaria y de ramas principales. Pequeños nódulos pulmonares de naturaleza indeterminada. Signos de obstrucción bronquial de los lóbulos inferiores por secreciones. Lesión focal hepática de aspecto indeterminado